Hallazgos:
Traquea y bronquios principales permeables. En el parénquima pulmonar no se observan focos de condensación, nódulos ni signos de enfermedad intersticial. Superficies pleurales normales. Grandes vasos de configuración y calibre conservado. Corazón de tamaño normal. Linfonodos hiliares y mediastínicos sin alteraciones.

Impresión:
Examen sin hallazgos significativos.